TC de tórax
Hallazgos: Aorta torácica de calibre y trayecto conservado en todos sus segmentos. Tronco de arteria pulmonar de 22 mm de diámetro. Corazón de tamaño normal. Se observan cuatro venas pulmonares, de calibre normal, sin evidencia de estenosis de los ostium. Linfonodos mediastínicos de tamaño normal. Superficies pleurales y pericardio sin alteraciones. Árbol traqueo bronquial principal permeable. Pulmones adecuadamente insuflados, sin imágenes de condensación ni nódulos. Esqueleto torácico sin alteraciones. Pequeño nódulo tiroideo derecho de 10 mm. Colelitiasis como hallazgo incidental.
Impresión: Sin evidencia de estenosis de venas pulmonares. Pequeño nódulo tiroideo derecho.